Hallazgos: Nódulo en segmento apical del lóbulo superior derecho que medía 1.75, mide .1.78. El nódulo del segmento anterior del lóbulo superior derecho, que medía 1.55, actualmente mide 1.79. El nódulo del segmento anterior del lóbulo superior izquierdo, que medía 1.5, actualmente mide 1.66. El nódulo del segmento basal lateral del lóbulo inferior izquierdo, que medía 1.73 mide 1.87 y el nódulo lingular inferior que medía 1.5 mide 1.62. No se observa aparición de nuevos nódulos. Superficies pleurales normales. No se observan linfonodos mediastínicos aumentados de tamaño. Grandes vasos de configuración y calibre normal.
Impresión: Aumento de tamaño de metástasis pulmonares.